Informe de TC de tórax
Hallazgos: Árbol traqueobronquial principal permeable. Ascenso del hemidiafragma derecho. Extensa retículo periférico bilateral de predominio basal y posterior, más marcado a derecha, asociado a bronquiectasias y bronquiolectasias por tracción bibasales y un área de panalización basal derecha. No se observan imágenes de condensación, opacidades en vidrio esmerilado ni nódulos sospechosos. Leve enfisema pulmonar paraseptal y centrolobulillar. Superficies pleurales y pericardio sin alteraciones. No se identifica derrame pleural. Corazón de tamaño normal. Grandes vasos mediastínicos de calibre trayecto normales. Leve ateromatosis cálcica aórtica. No se observa linfonodos mediastínicos ni hiliares aumentadas de tamaño. Esqueleto torácico sin lesiones de aspecto agresivo. Signos de daño hepático crónico y severa ascitis.
Impresión: Enfermedad intersticial difusa fibrosante, con patrón UIP asociada a enfisema pulmonar. Leve ateromatosis cálcica aórtica.